INFORME DE TC DE TÓRAX
DESCRIPCIÓN DE HALLAZGOS: Árbol tráqueo bronquial principal permeable. Grandes vasos mediastínicos de calibre y trayecto conservado. Placas cálcicas en arco aórtico y arterias coronarias. Pulmones adecuadamente insuflados, sin imágenes de condensación. Nódulo pulmonar de 7 mm en el segmento basal lateral del lóbulo inferior derecho. Nódulo pulmonar mal delimitado de 4 mm, en el segmento basal posterior del lóbulo inferior izquierdo. No se observa linfonodos mediastínicos aumentados de tamaño. No se observa derrame pleural ni neumotórax. En ventana ósea no se observa lesiones líticas evidentes. Tumor renal hipervascular de 5 cm. en riñón izquierdo.
IMPRESIÓN DIAGNÓSTICA: Nódulos pulmonares de características indeterminadas. Ateromatosis aórtica y de arterias coronarias. Tumor renal izquierdo, compatible con diagnóstico de referencia.